INFORME DE TC DE TÓRAX
HALLAZGOS: Tráquea y bronquios permeables, de calibre conservado. Leve a moderado derrame pleural bilateral simétrico. Condensación en ambos lóbulos inferiores de aspecto atelectásico asociado al derrame. La aorta ascendente mide 37 mm y la descendente 25 mm. El tronco de la arteria pulmonar principal mide 32 mm. Corazón de tamaño normal. Pericardio sin alteraciones. Linfonodos hiliares y mediastínicos de tamaño normal. Nódulos tiroideos bilaterales de hasta 9 mm de diámetro. Vía venosa con extremo en vena cava superior. Contenido hipodenso en la vena yugular interna derecha que puede estar en relación con una trombosis a este nivel.
IMPRESIÓN: Derrame pleural bilateral. Condensación atelectásica bibasal asociado al derrame. Aumento de calibre del tronco de la arteria pulmonar. Posible trombosis de vena yugular interna derecha. Se sugiere considerar evaluación con eco Doppler.